TC DE TÓRAX

ANTECEDENTES:
Tromboembolismo pulmonar.

DESCRIPCIÓN DE HALLAZGOS:
Adecuado contraste de arteria pulmonar y ramas principales. No se observa defectos de llene sugerentes de trombos. Tronco arterial pulmonar de calibre normal. Corazón aumentado de tamaño, a expensas de crecimiento de las aurículas, con relación VD/VI menor de 1.No se observa derrame pericárdico.Calcificaciones coronarias. Aorta torácica de calibre conservado, con placas de ateroma parietales mixtas. Linfonodos mediastínicos de tamaño normal. Linfonodos axilares bilaterales levemente aumentados de tamaño. Derrame pleural laminar bilateral. Vía aérea principal permeable. No se observa focos de condensación. Atelectasias bibasales. Engrosamiento del intersticio axial bilateral asociado a opacidades en vidrio esmerilado de distribución en parche y predominio central. Nódulos pulmonares en segmentos posterior de lóbulo superior derecho y lateral del lóbulo medio de hasta 6 mm. Esqueleto torácico sin lesiones destructivas. Secuela de fractura costal izquierda. Pequeña hernia hiatal por deslizamiento.

IMPRESIÓN DIAGNÓSTICA:
Sin evidencias de tromboembolismo pulmonar. Signos de edema pulmonar. Derrame pleural laminar bilateral. Pequeños nódulos pulmonares derechos de naturaleza indeterminada. Cardiomegalia. Ateromatosis aortocoronaria.